TC de tórax

Hallazgos:
Tráquea y bronquios principales permeables. No se observan imágenes de condensación. Pequeña opacidad nodular en vidrio esmerilado de 5 mm en língula (imagen 150). Nódulo sólido en segmento basal posterior del LID de 8 mm (imagen 256 e imagen 174 en prono). Pequeño nódulo triangular y adosado de 3 mm en el lóbulo superior derecho (imagen 101), con el aspecto de un linfonodo intrapulmonar. Opacidad de aspecto atelectásico basal posterior izquierda. Superficies pleurales y pericardio sin alteraciones. Grandes vasos mediastínicos de calibre normal, permeables. Como variante anatómica la arteria vertebral izquierda se origina del arco aórtico. No se identifican linfonodos mediastínicos mayores de 10 mm. Remanente de tejido tímico en mediastino anterior. Esqueleto torácico sin lesiones de aspecto destructivo ni infiltrativo evidentes.

Impresión diagnóstica:
Pequeños nódulos sólido derecho y subsólido izquierdo de naturaleza indeterminada.